TOMOGRAFÍA COMPUTADA DE TÓRAX
HALLAZGOS: Vía aérea traqueo-bronquial principal permeable. Pulmones sin focos de condensación ni nódulos sospechosos. Leves cambios cicatriciales apicales periféricos bilaterales. Nódulo de 3 mm en el LSI (imagen 67). Escaso vidrio esmerilado basal izquierdo inespecífico. Superficies pleurales y pericárdicas sin alteraciones. Corazón de tamaño normal. Grandes vasos mediastínicos se calibre y trayecto normal. Aterosclerosis aórtica. El tronco de la arteria pulmonar mide 23 mm. y la aorta ascendente mide 33 mm. No se observan linfonodos mediastínicos mayores a 10 mm. en su diámetro menor. Esqueleto torácico sin lesiones destructivas. Esófago distendido con contenido en su interior.
IMPRESIÓN: Pequeño nódulo pulmonar izquierdo de naturaleza indeterminada. Leves cambios fibrosos apicales.